Informe de TC de tórax
Descripción de hallazgos: Aorta torácica de calibre y trayecto conservado en todos sus segmentos. No se observa flap de disección, hematomas ni ulceras. Medidas de la aorta: Segmento Medida (mm) Anillo valvular aórtico 24 Porción sinusal 32 Unión sino-tubular 27 Aorta ascendente proximal 31 Aorta descendente 20 Tronco de la arteria pulmonar de 22 mm de diámetro. Corazón de tamaño normal. Linfonodos mediastínicos de tamaño normal. Superficies pleurales y pericardio sin alteraciones. Árbol traqueo-bronquial principal permeable. Pulmones adecuadamente insuflados, sin imágenes de condensación ni nódulos. Esqueleto torácico sin lesiones.
Impresión: Examen sin hallazgos de significado patológico.